Informe de TC de tórax
Antecedentes: Miastenia gravis. Obs timoma.
Hallazgos: Tráquea y bronquios permeables, de calibre conservado. Parénquima pulmonar sin focos de condensación. Banda atelectásica subsegmentaria en el lóbulo medio. Varios pequeños nódulos pulmonares bilaterales, algunos de ellos calcificados con aspecto de granulomas. No se observan nódulos sospechosos. Superficies pleurales normales, sin derrame. Aorta torácica y arteria pulmonar de calibre conservado. Pequeñas placas de calcio en la pared aórtica. Corazón de tamaño normal. No se observan adenopatías hiliares o mediastínicas. No hay evidencias de aumento de tamaño del timo o masa mediastínica anterior. Pequeña hernia hiatal por deslizamiento. Nódulo suprarrenal derecho 23 mm compatible con un adenoma. Estructura ósea sin lesiones destructivas o infiltrativas.
Impresión: Examen sin hallazgos sugerentes de hiperplasia tímica o timoma. Pequeña hernia hiatal por deslizamiento. Aterosclerosis aórtica.